TC de tórax
Descripción de hallazgos: Vía aérea principal permeable. No se observa condensaciones ni nódulos pulmonares mayores de 5 mm. Gran hernia de Morgagni derecha, mide 12 x 10 x 9 cm en sus ejes principales, en su interior se identifica asas de colon transverso y además desplaza levemente el corazón hacia la izquierda y las porciones más distales del lóbulo medio y el lóbulo inferior ipsilateral. El defecto diafragmático mide 33 mm de diámetro. No se observan signos de complicación. Corazón de tamaño normal. Ateromatosis coronaria. Pericardio y pleura sin alteraciones evidentes. Ateromatosis aórtica. Disminución del calibre de la aorta descendente distal con diámetro menor de 12 mm. Arteria pulmonar de calibre conservado. No se observa linfonodos mediastínicos mayores de 10 mm. Esqueleto torácico sin lesiones destructivas ni traumáticas.
Impresión: Hernia de Morgagni. Ateromatosis aórtica y coronaria